Hallazgos:
Se obtiene contraste adecuado de la arteria pulmonar y sus ramas. No se observa defectos de llene sugerentes de trombo. Tronco de la arteria pulmonar de calibre normal. Cámaras cardíacas de tamaño normal. Árbol tráqueo-bronquial principal permeable. Aorta de trayecto y calibre normales Pulmones bien insuflados, sin imágenes de condensación ni nódulos. No se observa derrame pleural. No se observa linfonodos mediastínicos aumentados de tamaño.

Impresión:
Examen sin evidencias de TEP ni neumonia